Tomografía computada de tórax
Descripción de hallazgos: Árbol traqueo-bronquial principal permeable. Pulmones adecuadamente insuflados, sin imágenes de condensación ni nódulos. Superficies pleurales y pericardio sin alteraciones. Corazón de tamaño normal. Grandes vasos mediastínicos de trayecto y calibre normales. No se observan linfonodos mediastínicos aumentados de tamaño. Pequeño linfonodo axilar izquierdo calcificado. Esqueleto torácico sin lesiones. Algunos granulomas esplénicos calcificados.
Impresión diagnóstica: Examen sin hallazgos de significado patológico.